Tomografía computada de tórax

Descripción de hallazgos:
Árbol tráqueo-bronquial principal permeable. Engrosamiento parietal focal en tercio superior de la tráquea que se modifica con la tos, correspondiendo a secreción. Grandes vasos mediastínicos de trayecto y calibre normal. Pulmones bien insuflados, sin imágenes de condensación. Numerosos nódulos sólidos, bilaterales (mas de 20), algunos adosados y bordes poligonales, los mayores de 7 mm ubicados en los segmentos basal anterior del LID, en língula y en segmento basal lateral del LII. El resto de los nódulos entre 3 y 6 mm. No se observa derrame pleural. No se observa linfonodos mediastínicos aumentados de tamaño. Corazón de tamaño normal.

Impresión:
Numerosos nódulos pulmonares bilaterales de aspecto indeterminado.